Informe de TC de tórax
Descripción de hallazgos: Árbol tráqueo-bronquial principal permeable. Pulmones bien insuflados, sin imágenes de condensación. Opacidad focal en vidrio esmerilado en segmento anterior del LSD de 12 mm. Pequeños nódulos calcificados en segmento anterior del LSD. No se observa derrame pleural. No se observa linfonodos mediastínicos aumentados de tamaño. Grandes vasos mediastínicos de trayecto y calibre normal, permeables. Corazón de tamaño normal.
Impresión: Opacidad focal en vidrio esmerilado en LSD, se sugiere control en 3 meses para evaluar si corresponde a lesión estable o transitoria.